Informe de TC de tórax

Descripción de hallazgos:
Árbol traqueobronquial principal permeable. Pulmones hipoinsuflados. Opacidades en vidrio esmerilado que comprometen todos los lóbulos pulmonares, de predominio basal y en zonas dependientes. No se observan focos de condensación ni nódulos de aspecto sospechoso. Superficies pleurales y pericardio sin alteraciones. Corazón de tamaño normal. Grandes vasos mediastínicos de trayecto de calibre normal. Ateromatosis aórtica y de vasos supraaórticos. Dudoso defecto de llene de la arteria segmentaria basal posterior derecha, puede estar en contexto de artefacto por falta homogeinización del contraste, y menos posiblemente por tromboembolismo. No se identifican linfonodos mediastínicos mayores de 10 mm. No se observan lesiones óseas de aspecto agresivo.

Impresión diagnóstica:
Opacidad en vidrio esmerilado que comprometen todo los lóbulos pulmonares, que puede estar en contexto de hipoventilación. Ateromatosis aórtica y de vasos supraaórticos. Dudoso defecto de llene de la arteria segmentaria basal posterior derecha en este estudio con protocolo no angiográfico, que puede estar en contexto de artefacto por falta homogeinización del contraste, y menos posiblemente por tromboembolismo. Correlacionar con clínica y laboratorio, y de estimarse clínicamente necesario controlar con angioTC.